Hallazgos:
Examen con limitaciones técnicas por artefacto de movimiento. Se logra adecuado contraste a nivel de arteria pulmonar y ramas segmentarias. No se observan defectos de llene sugerentes de trombos. Arteria pulmonar a nivel de la bifurcación de calibre normal. Cámaras cardiacas de tamaño normal, sin desviación de septo y con relación VD/VI menor a 1. No hay derrame pericárdico. Árbol tráqueo-bronquial principal permeable. Tubo endotraqueal a 2,2 cm de la carina. Grandes vasos mediastínicos de trayecto y calibre normal. Pulmones bien insuflados. Extensas opacidades bilaterales en vidrio esmerilado y condensaciones con predominio de estas últimas, en posiciones declives comprometiendo los segmentos posteriores de ambos lóbulos superiores y e inferiores, asociado a la presencia de engrosamiento septal hacia los segmentos superiores. No se observa derrame pleural. No se observa linfonodos mediastínicos aumentados de tamaño. Esófago de calibre normal, con sonda en su interior. En cortes altos de abdomen se observa excreción renal de medio de contraste por examen previo, y la presencia de lesiones hipodensas renales bilaterales sugerentes de quistes. Vía venosa yugular cuyo extremo distal se ubica en vena axilar derecha. Fracturas costales bilaterales.

Impresión diagnóstica:
Examen negativo para tromboembolismo pulmonar. Extensas condensaciones bilaterales, asociados a áreas de vidrio esmerilado que pueden estar en contexto de edema pulmonar. Mal posición de vía venosa central derecha. Fracturas costales bilaterales.